Informe de TC de tórax
Descripción de hallazgos: Árbol tráqueo-bronquial principal permeable. Engrosamiento bronquial bilateral, mayor en las regiones basales. Enfisema pulmonar centrolobulillar tenue con al menos dos quistes enfisematosos derechos, el mayor de ellos de 14 mm. Banda atelectásica en lóbulo inferior izquierdo. No se observan focos condensación. Nódulo de 4 mm en el lóbulo medio. Granuloma calcificado en el LSI. No se observa linfonodos mediastínicos aumentados de tamaño. No se aprecia derrame pleural Grandes vasos mediastínicos de trayecto y calibre normal. Corazón de tamaño normal.
Impresión diagnóstica: Enfisema pulmonar. Pequeño nódulo pulmonar derecho de naturaleza indeterminada.